HALLAZGOS: Árbol traqueo-bronquial principal permeable. Múltiples nódulos sólidos pulmonares bilaterales, con predominio en campo pulmonar derecho, de bordes lobulados y de distintos tamaños, además de dos masas en LID la mayor de ellas de 37 mm, la que contacta la pleura diafragmática e impresiona infiltrarla a nivel del seno costofrénico posterior ipsilateral. La masa del LID compromete los bronquios segmentarios basales posterior y lateral, condicionando atelectasia a ese nivel. Masa mediastinica central derecha de aspecto neoplásico, que mide 75 x 45 mm de diámetro que impronta pared anterior de traquea distal, contacta rama derecha de la arteria pulmonar estenosandola y amputa la vena pulmonar superior derecha. La lesión descrita comprime el bronquio fuente y amputa el bronquio para el LSD y del LM, lo que provoca una atelectasia de éstos. Disminución significativa calibre de la vena cava superior. Signos de trombosis del tronco braquiocefálico derecho. Circulación colateral venosa. Corazón de tamaño normal. Pericardio sin alteraciones Aorta torácica de trayecto y calibre conservado. Leve derrame pleural derecho y engrosamiento pleural asociado, irregular y nodular. Lesión lítica del cuerpo vertebral de T11 con compromiso de la cabeza y cuello de la costilla derecha a este nivel..Sin otras lesiones torácicas traumáticas ni infiltrativas evidentes. Edema superficial de la regiones axilares.
IMPRESIÓN: Masas pulmonares derechas y numerosos nodulos pulmonares bilaterales de predominio derecho que corresponden a metástasis. Masa hiliar y mediastinica neoplásica con compromiso vascular y bronquial según lo descrito, y atelectasias secundarias. Compromiso infiltrativo neoplasico de la pleura a derecha con extensión a pared torácica en la base derecha. Lesion litica en cuerpo vertebral y costilla derecha de T11, compatible con compromiso secundario. Disminución de calibre de la vena cava superior y trombosis del tronco braquiocefálico derecho.